TC de tórax
Descripción de hallazgos: Vía aérea principal permeable. No se observa imágenes de condensación. No se observa derrame pleural ni neumotórax. Grandes vasos mediastínicos de trayecto y calibre conservados. Corazón de tamaño normal. Extensas calcificaciones en arterias coronarias. Stent en arteria descendente anterior. Linfonodos mediastínicos de tamaño normal.
Impresión: Ateromatosis cálcica de arterias coronarias.